Descripción de hallazgos:
Árbol tráqueo bronquial principal permeable. Pulmones adecuadamente insuflados. No se observa foco de condensación ni nódulos sospechosos. Corazón de tamaño normal. Grandes vasos mediastínicos de calibre y trayecto normales. Escasas placas calcificadas en las paredes aórticas. No se observa linfonodos mediastínicos aumentados de tamaño. Finas bandas residuales en la base pulmonar izquierda. Pequeñas calcificaciones pleurales, inespecíficas a derecha.

Impresión:
Sin hallazgos patológicos significativos.